Informe de TC de tórax
Hallazgos: Tráquea y bronquios permeables. Signos inflamatorios bronquiales en el segmento anterior y posterior del lóbulo superior derecho, lóbulo medio, segmento anterior del lóbulo superior izquierdo caracterizado por moderado engrosamiento bronquial, opacidades en vidrio esmerilado peribronquiales y bandas atelectásicas. En el segmento medial del lóbulo medio se visualiza leve dilatación bronquial cilíndrica impactactación mucosa de la vía aérea. No se observan focos de condensación ni nódulos mayores de 3 mm. Superficies pleurales normales. Grandes vasos de trayecto y calibre conservado. Corazón de tamaño normal. Pericardio sin alteraciones. Linfonodos hiliares y mediastínicos dentro de rangos normales.
Impresión: Signos inflamatorios bronquiales en los segmentos descritos.